TC DE TÓRAX
HALLAZGOS: Árbol traqueo bronquial principal permeable. No se observa imágenes de condensación . Nódulo en vidrio esmerilado Turbo de 4 mm en lóbulo superior derecho (imagen 160). Superficie pleural del pericardio sin alteraciones. Corazón de tamaño normal. Grandes vasos mediastínicos de trayecto y calibre normales. No se observan linfonodos mediastínicos aumentados de tamaño. Esqueleto torácico sin lesiones traumáticas ni infiltrativas.
IMPRESIÓN DIAGNÓSTICA: Diminuto nódulo pulmonar subsólido, de naturaleza indeterminada, se sugiere controlar con tomografía de baja dosis en tres meses.